TC DE TÓRAX

HALLAZGOS:
Artefacto de movimiento respiratorio, que degrada la calidad de la imagen. Vía aérea principal permeable. Moderado neumotórax izquierdo. Tubo pleural izquierdo con extremo hacia el ápice del espacio pleural. Imagenes de enfisema paraseptal leve y/o blebs en los lóbulos superiores. Opacidades en vidrio esmerilado peribroncovasculares en el pulmón izquierdo, mayores en el lóbulo superior. No se observa derrame pleural. Grandes vasos mediastínicos de calibre conservado. Corazón de tamaño normal, algo desplazado por el neumotórax izquierdo. Calcificaciones en arterias coronarias. Linfonodos mediastínicos de tamaño normal. Enfisema de las partes blandas en la pared toracoabdominal izquierda y de la región supraclavicular.

IMPRESIÓN:
Neumotórax izquierdo moderado, con imagenes de enfisema paraseptal o blebs en los lóbulos superiores. Opacidades en vidrio esmerilado pulmonares izquierdas que pudieran ser por edema ex vacuo. Ateromatosis cálcica de arterias coronarias. Enfisema de las partes blandas de la pared toracoabdominal y región supraclavicular izquierda.